TC de tórax

Hallazgos:
Árbol traqueo-bronquial principal permeable. No se observan imágenes de condensación ni nódulos mayores a 4 mm en este estudio. Corazón de tamaño conservado. Grandes vasos mediastínicos de calibre conservado. El tronco de la arteria pulmonar mide 24 mm y la aorta ascendente mide 28 mm. Como variante anatómica se identifica origen de la arteria vertebral izquierda en relación al cayado aórtico. Placas ateromatosas a nivel del arco aórtico, algunas de ellas calcificadas. No se observan linfonodos mayores de 10 mm. No observo lesiones óseas destructivas en este estudio. Pequeño nódulo tiroideo derecho de 7 mm.

Impresión:
Examen sin hallazgos sugerentes de diseminación de su enfermedad en el tórax. Nódulo tiroideo derecho.